Hallazgos:
Árbol tráqueo-bronquial principal permeable. Grandes vasos mediastínicos de trayecto y calibre normal. Foco de condensación con disminución de volumen en segmento apical y posterior del LSD No se observa derrame pleural. No se observan linfonodos mediastínicos aumentados de tamaño. Corazón de tamaño normal. Ascenso del hemidiafragma derecho.

Impresión:
Condensación en el LSD Se sugiere controlar.